TOMOGRAFÍA COMPUTADA DE TÓRAX
DESCRIPCIÓN DE HALLAZGOS: Árbol tráqueo-bronquial principal permeable. Grandes vasos mediastínicos de trayecto y calibre normal. Corazón de tamaño normal. Hemidiafragma derecho ascendido. Relleno alveolar en segmentos basales anterior y lateral del lóbulo inferior derecho, sugerente de atelectasia. Finas bandas atelectásicas en lóbulo inferior izquierdo. Se observa además opacidad nodular de 6 mm en segmento superior de lóbulo inferior izquierdo. No se observa derrame pleural. No se observa linfonodos mediastínicos aumentados de tamaño. Sonda enteral con borde inferior infradiafragmático.
IMPRESIÓN DIAGNÓSTICA: Atelectasia en segmentos basales del lóbulo inferior derecho. Bandas atelectásicas en lóbulo inferior izquierdo. Opacidad en LII que puede ser de origen inflamatorio, se sugiere controlar.